Tomografía computada de tórax
Descripción de hallazgos: Examen técnicamente adecuado, suficiente de contraste a nivel del tronco de la arteria pulmonar y sus principales ramas. Defecto de llene central en rama segmentaria para el lóbulo medio, compatible con trombo. No se observan otros defectos de llene. El tronco de la arteria pulmonar es de calibre normal, mide hasta 29 mm. No se observan signos de sobrecarga del ventrículo derecho. Relación VD/VI menor a 1. Aorta de calibre y trayecto conservado. Placas de ateroma calcificadas parietales aortica y de troncos supraaorticos. Como variante anatómica la arteria carótida común izquierda nace de un tronco común como en el tronco braquiocefálico derecho. Corazón de tamaño normal. No se observa derrame pericárdico. Derrame pleural bilateral, de leve cuantía. No se observan linfonodos mediastínicos mayores de 10 mm de diámetro menor. Foco de condensación en el segmento lateral del lóbulo medio, sugerente de infarto pulmonar. Focos de condensación - atelectasia, que comprometen parcialmente ambos lóbulos inferiores. También existe foco de relleno alveolar en la periferia de la língula. Árbol traqueobronquial principal permeable. Clips de colecistectomía en el lecho vesicular.
Impresión diagnóstica: Tromboembolismo pulmonar agudo segmentario de la rama para el lóbulo medio, sin signos de sobrecarga derecha. Signos de infarto pulmonar en el segmento lateral del lóbulo medio. Derrame pleural bilateral asociado a focos de condensación - Atelectasias bibasales y en la língula. Ateromatosis aórtica de troncos supraaórticos. NOTA : Se notifica telefonicamente a médico de urgencia (Dra. [NOMBRE]) de diagnostico critico de TEP.